Tomografía computada de tórax
Descripción de hallazgos: Tubo endotraquel bien posicionado, con extremo distal a 4,5 cm de la carina. Sonda enteral avanzada hacia estomago. Vía venosa central, con su extremo distal en vena cava superior. Tráquea y bronquios principales, permeables. Grandes vasos mediastínicos de trayecto y calibre normal, con múltiples placas calcicas parietales en arco aórtico y vasos supra aórticos. Múltiples focos de condensación de predominio en segmentos apicales del pulmón derecho y en ambas bases pulmonares, asociados a nódulos y leve derrame pleural bilateral, mayor a derecha. Linfonodos mediastínicos menores de 10 mm. De diámetro menor. Corazón de tamaño normal, con calcificaciones en arterias coronarias. Leve derrame pericardico. Elementos de fijación transpedunculares a nivel lumbar. Cortes abdominales muestran colelitiasis múltiple.
Impresión: Múltiples focos neumónicos de distribución gravitatorio dependiente, sugerente de etiología aspirativa, asociado a leve derrame pleural bilateral, mayor a derecha. Leve derrame pericardico. Colelitiasis.